Hallazgos: Examen técnicamente adecuado, con buena opacificación de la arteria pulmonar y sus ramas. No se observan defectos de lleno del árbol arterial pulmonar compatibles con trombos. Tronco de la arteria pulmonar de 27 mm de diámetro. Cámaras cardíacas aumentadas de tamaño, a expensas de ambas aurículas, alcanzando un diámetro a derecha de 49 mm y a izquierda de 62 mm. Relación VD/VI < 1. Pericardio sin alteraciones. Arbol traqueobronquial principal permeable, con aplanamiento de la pared traqueal posterior, en contexto de hipoventilación. No se observan imágenes de condensación ni nódulos pulmonares sospechosos. Atelectasia subsegmentarias de los segmentos basales posteriores bilaterales. Vidrio esmerilado difuso bilateral, posiblemente por hipoventilación. Derrame pleural bilateral moderado, levemente mayor a derecha, sin signos de loculación. Ateromatosis cálcica de vasos supraaórticos y aorta. No se identifican adenopatías mediastínicas o hiliares. Esqueleto óseo torácico sin lesiones de aspecto agresivo.
Impresión diagnóstica: Examen sin evidencia tromboembolismo pulmonar. Derrame pleural bilateral moderado, sin signos de loculación. Cardiomegalia, a expensas de mayor tamaño auricular. Atelectasias subsegmentarias bibasales. Vidrio esmerilado difuso bilateral, posiblemente por hipoventilación. Ateromatosis aórtica y de vasos supraaórticos.